INFORME DE TC DE TÓRAX

HALLAZGOS:
Tráquea y bronquios principales permeables de calibre normal. Pulmones disminuidos de volumen, presentan compromiso difuso caracterizado por opacidad reticular fina intra lobulillar, de distribución preferente cortical y en lóbulos superiores, y focos de consolidación predominantemente peri bronquiales comprometiendo los lóbulos inferiores, estos han aumentado con respecto a estudio previo disponible. No se han hecho evidentes áreas de panalización ni bronquiectasias. Corazón y vasos del mediastino de calibre y trayecto normal y finas calcificaciones de la aorta. No observo derrame pericárdico ni derrame pleural. Ganglios mediastínicos levemente aumentados de tamaño hasta 10 mm en ubicación paratraqueal inferior. Arteria pulmonar de calibre en límites normales. Tiroides levemente aumentada de tamaño. Imágenes lineales densas compatibles con elementos de sutura post biopsia a nivel de lóbulo medio y lóbulo inferior derecho. Mínimo enfisema de partes blandas de la pared torácica en la región infra mamaria derecha.

IMPRESIÓN:
Control de enfermedad pulmonar difusa, que demuestra un aumento del componente de relleno alveolar, especialmente en ambos lóbulos inferiores. Bocio.